TC de tórax
Hallazgos: Examen técnicamente adecuado, con buena opacificación de la arteria pulmonar y sus ramas principales. No se observan defectos de llene en el árbol arterial pulmonar compatibles con trombos. Tronco de la arteria pulmonar de 27 mm de diámetro. Incurvación globalmente aumentada de tamaño, y cámaras cardiacas con relación VD/VI < 1. Grandes vasos mediastínicos sin alteraciones. No se observan linfonodos mediastínicos aumentados de tamaño. Superficies pleurales y pericardio sin alteraciones. Árbol traqueo-bronquial principal permeable. Atelectasias subsegmentarias en ambos campos pulmonares. No se observan imágenes de condensación ni nódulos de carácter sospechoso. Placas y tornillos de osteosíntesis transpediculares en los segmentos torácicos altos. Fractura del cuerpo del esternón.
Impresión: Examen sin evidencias de tromboembolismo pulmonar.